Hallazgos: Árbol traqueobronquial principal de calibre conservado y permeable. No se identifican imágenes de condensación. No se observa derrame pleural ni neumotórax. Aorta torácica, arteria pulmonar y troncos arteriales supraaórticos de calibres conservados y permeables. Corazón de tamaño normal. No se observa derrame pericárdico. No se identifican linfoadenopatías mediastínicas.
Impresión diagnóstica: Examen sin hallazgos de significado patológico.